Informe de TC de tórax

Descripción de hallazgos:
Nódulo de 5 mm de diámetro en el segmento basal posterior del lóbulo inferior derecho. Nódulo de 2 mm de diámetro en el segmento anterior del lóbulo superior derecho. El árbol traqueo bronquial principal se observa permeable. Relajación de la pared posterior de la traquea proximal. Las estructura vasculares mediastínicas no presentan alteraciones. Calcificaciones parietales aórticas. No se observa linfonodos mediastínicos aumentados de tamaño. Cámaras cardiacas de tamaño normal. En mediastino mayor se observa algunos linfonodos de tamaño dentro de rangos normales, menores de 1 cm en el eje menor.